Informe de TC de tórax

Hallazgos:
Aorta torácica de calibre y trayecto conservados en todos sus segmentos. La raíz de la aorta es de calibre normal. Válvula aórtica de tres velos funcionalmente bicúspide, con fusión de los velos coronaria lado derecho e izquierdo. Apertura valvular normal, sin evidencia de estenosis. Medidas de la aorta: Segmento Medida (mm) Anillo valvular aórtico 30 x 25 Porción sinusal 34 x 34 x 33 Unión sino-tubular 24 X 24 Aorta ascendente proximal 24 X 22 Aorta ascendente distal 23 x 20 Arco aórtico transverso 20 x 20 Arco aórtico distal 21 x20 Istmo 20 x 18 Aorta descendente 20 x 19 Aorta infradiafragmática 17 x 17 Aorta a la altura del tronco celíaco 17 x 17 Aorta a la altura de la arteria mesentérica superior 17 x 16 Aorta a la altura de las arterias renales 15 x 14 Tronco de la arteria pulmonar de 24 mm de diámetro. Cámaras cardíacas de tamaño conservado. El origen de las coronarias es normal. Linfonodos mediastínicos de tamaño normal. Superficies pleurales y pericardio sin alteraciones. Árbol traqueo-bronquial principal permeable. Pulmones adecuadamente insuflados, sin imágenes de condensación ni nódulos. Esqueleto torácico sin lesiones.

Impresión:
Válvula aórtica funcionalmente bicúspide.